Informe de TC de tórax

Descripción de hallazgos:
Árbol traqueo bronquial principal permeable. Múltiples focos de relleno alveolar y en vidrio esmerilado bilaterales asociadas a nódulos centrolobulillares con aspecto de árbol en brote, de menor tamaño que en examen anterior. No han aparecido nuevos focos de condensación. Supercificie pleural y pericárdica sin alteraciones. Corazón de tamaño normal. Grandes vasos mediastínicos de calibre y trayecto normales. Placas de ateroma calcificadas en el arco aórtico y en las arterias coronarias. Persisten sin cambios significativos los linfonodos aumentados de tamaño paratraqueales y en la región subcarinal. Esqueleto óseo sin lesiones destructivas. Cambios degenerativos de la columna dorsal.

Impresión:
Disminución significativa de los focos de relleno alveolar y las opacidades nodulares visibles en tomografía previa. Resto del estudio sin variaciones.